Tomografía computada de tórax

Descripción de hallazgos:
Árbol traqueo-bronquial principal permeable. Tubo traqueal a 20 mm de la carina. Atelectasia del lóbulo inferior derecho y segmentos basales posterior y lateral del lóbulo inferior izquierdo. Han aparecido focos de relleno alveolar bilaterales y en vidrio esmerilado predominantemente periféricos, de distribución en parche, la mayor de ellas en el segmento anterior del lóbulo superior izquierdo. Moderado derrame pleural bilateral mayor a derecha, con densidad cercana al agua y signos de loculación a derecha, que impresionan de mayor cuantía respecto a estudio previo. Pericardio sin alteraciones. Corazón de tamaño normal. Calcificaciones valvulares mitroaórticas. Grandes vasos mediastínicos de calibre y trayecto normales. Calcificaciones parietales de aorta y troncos supraaórticos. Catéter venoso central con extremo distal en vena cava superior. Adenopatías mediastínicas y retrocrurales de hasta 28 mm, sin cambios respecto a estudio previo. Linfonodos cervicales inferiores levemente aumentados de tamaño. No se identifican lesiones óseas de aspecto agresivo. Fracturas costales bilaterales antiguas. Sonda enteral con extremo distal en estómago.

Impresión:
Aparición de focos de relleno alveolar y en vidrio esmerilado bilaterales, probablemente de origen inflamatorio - infeccioso. Moderado derrame pleural bilateral mayor a derecha, de mayor cuantía respecto a estudio previo con algunos signos de loculación. Adenopatías mediastínicas y retrocrurales sin cambios. Resto sin cambios significativos.